Tomografía computada de tórax
Hallazgos: Árbol traqueo-bronquial principal permeable. Pulmones adecuadamente insuflados, sin imágenes de condensación. Se identifica nódulo de bordes lobulados y espiculados, con presencia de broncograma aéreo, que retrae la cisura menor y presenta realce significativo ubicado en el lóbulo medio que mide 21 x 24 mm en el plano sagital. Superficies pleurales y pericardio sin alteraciones. Corazón de tamaño normal. Grandes vasos mediastínicos de trayecto y calibre normales. No se observan linfonodos mediastínicos o hiliares aumentados de tamaño. Esqueleto torácico sin lesiones traumáticas ni infiltrativas evidentes.
Impresión: Nódulo pulmonar derecho de aspecto neoplásico. Indispensable estudio histológico.